TC DE TÓRAX

DESCRIPCIÓN DE HALLAZGOS:
Examen técnicamente adecuado, con buena opacificación de la arteria pulmonar y sus ramas. No se observa defectos de llene sugerentes de trombos. Tronco de la arteria pulmonar mide 30 mm. Restantes grandes vasos mediastínicos de calibre normal. Origen común de ACC izquierda y braquicefálica derecha como variante. Leve dilatación del VD, con relación VD/VI < a 1. Pericardio fino. Se han agregado adenopatías paratraqueales inferiores e hiliares a derecha, de hasta 11 mm. No se observa derrame pleural. Vía aérea central permeable. Mayor extensión y significativa consolidación del compromiso pulmonar bilateral, con extensos focos de condensación predominantemente periféricos en lóbulos superiores e inferiores, con áreas de respeto subpleural en estos últimos. Persisten áreas en crazy paving. No se observa lesiones óseas de aspecto agresivo. Resto sin variaciones.

IMPRESIÓN DIAGNÓSTICA:
Sin evidencia de tromboembolismo pulmonar. Leve dilatación del tronco de la arteria pulmonar y del VD, que pueden traducir signos de sobrecarga derecha. Progresión del compromiso parenquimatoso pulmonar, con mayor extensión y significativa condensación de los focos neumónicos bilaterales. Adenopatías hiliares y mediastínicas, de aspecto reactivo. Resto sin variaciones.